Antecedentes:
Inmunosupresión en estudio, sospecha de tuberculosis miliar en tratamiento iniciado en el extrasistema.

Descripción de hallazgos:
Vía aérea principal permeable. Extensos focos de condensación que comprometen las regiones centrales de los lóbulos superiores. Rodeando los focos, así como en lóbulo medio, língula y lóbulos inferiores se observa pequeños nódulos de distribución centrolobulillar y vidrio esmerilado, también de predominio peribroncovascular. Derrame pleural laminar bilateral. No se observa neumotórax ni quistes pulmonares. Grandes vasos mediastínicos permeables. Corazón de tamaño conservado. Leve cantidad de líquido pericárdico. Adenopatías cervicales inferiores, paratraqueales superiores derechas e inferiores bilaterales, prevasculares, subaórticas, subcarinales e hiliares bilaterales de hasta 13 mm en el eje menor, sin áreas hipodensas. Esqueleto torácico sin lesiones traumáticas o infiltrativas. Catéter yugular derecho con extremo distal en vena cava superior.

Impresión diagnóstica:
Compromiso alveolar multifocal compatible con etiología inflamatoria - infecciosa. Considerar germen oportunista. Adenopatías hiliares y mediastínicas. Derrame pleural laminar bilateral.